TC de tórax

Hallazgos:
Examen técnicamente adecuado, con buena opacificación de la arteria pulmonar y sus ramas. No se observan defectos de llenado en el árbol arterial pulmonar compatible con trombos. Tronco arteria pulmonar de calibre normal, mide 26mm. Cámaras cardíacas de tamaño normal, con relación VD/VI menor a 1. Leve derrame pericárdico, sin cambios. Grandes vasos mediastínicos de calibre trayecto normales. Superficies pleurales sin alteraciones. Se ha resuelto derrame pleural bilateral. Árbol traqueobronquial principal permeable. No se observan imágenes de condensación ni nódulos sospechosos. Atelectasias subsegmentarias bibasales y lingulares que han disminuido respecto a estudio previo. Disminución de volumen de lóbulos inferiores. No se observan linfonodos mediastínicos aumentados de tamaño. Linfonodos axilares bilaterales, de mayor cuantía a izquierda de hasta 10mm, sin cambios. Esqueleto torácico sin lesiones de aspecto agresivo. Leve aerobilia, de similar cuantía.

Impresión diagnóstica:
Examen sin evidencia tromboembolismo pulmonar. Leve derrame pericárdico, sin cambios. Resolución del derrame pleural. Leve aerobilia, sin cambios.